TC de tórax
Hallazgos: Árbol tráqueo-bronquial principal permeable, con algunas secreciones en el lumen de la tráquea. Ascenso del hemidiafragma izquierdo. Algunos nódulos pulmonares bilaterales menores de 4 mm. Atelectasia parcial de los lóbulos inferiores. Leve derrame pleural izquierdo y laminar a derecha. Grandes vasos mediastínicos de trayecto normales, con placas de ateroma parietales aórticas calcificadas. Arteria pulmonar levemente aumentada de calibre, mide 32 mm. Hernia hiatal por deslizamiento con fondo gástrico ascendido al tórax. No se observa linfonodos mediastínicos aumentados de tamaño. Leve aumento de tamaño del ventrículo derecho. Calcificaciones en arterias coronarias. Fracturas costales bilaterales posteriores, a derecha de aspecto subagudo. Aplastamiento y esclerosis de cuerpo vertebral T11 sin aumento de partes blandas asociado.
Impresión diagnóstica: Hernia hiatal por deslizamiento con fondo gástrico ascendido al tórax. Leve derrame pleural izquierdo y derrame laminar a derecha. Dilatación ventricular derecha leve. Ateromatosis cálcica aórtica y de arterias coronarias. Aplastamiento y esclerosis de cuerpo vertebral dorsal inferior.